HALLAZGOS:
Árbol traqueobronquial principal permeable. Pulmones adecuadamente insuflados, tenues opacidades lineales irregulares, y en vidrio esmerilado de distribución periférica y predominio basal, sin variación significativa. Múltiples nódulos pulmonares calcificados de aspecto benigno sin cambios. Mínimo enfisema pulmonar. Pequeña cicatriz retráctil en la en segmento posterior del lóbulo superior derecho. Corazón de tamaño normal. La aorta ascendente mide 43 mm, arco aórtico y aorta descendente de calibre normal. Troncos supraaórticos permeables sin estenosis. No hay adenopatías mediastínicas. La superficies pleurales, y pericardio no muestran alteraciones. No hay lesiones óseas destructivas.

IMPRESIÓN DIAGNÓSTICA:
Sin evidencia de diseminación torácica. Leve enfisema asociado a bronquiolitis respiratoria con fibrosis. Dilatación de aorta ascendente, sin cambios.